INFORME DE TC DE TÓRAX

HALLAZGOS:
Contraste adecuado de la arteria pulmonar y sus ramas principales, no se identificaron defectos de llenado que sugieran trombos. Tronco arterial pulmonar dilatado, mide 31 mm. Aorta de calibre normal y permeable, con algunas calcificaciones parietales. Corazón de tamaño normal. Calcificaciones en el anillo mitral, no se observa derrame pericárdico. No se identificó derrame pleural. Pequeña hernia hiatal por deslizamiento. No se observan linfonodos mediastínicos o hiliares mayores de 10 mm. Vía aérea principal permeable. Numerosos focos de vidrio esmerilado parcheados bilaterales en todos los lóbulos, con predominio periférico, en varias zonas con engrosamiento septal, lo que da un patrón de "empedrado". No se observa condensaciones. Opacidades irregulares subpleurales bibasales asociadas a algunas bronquiectasias y bronquiolectasias por tracción, sin panalización. Sin lesiones óseas de carácter agresivo. Lesiones hepáticas hipodensas de aspecto quístico en ambos lóbulos.

IMPRESIÓN:
Sin evidencias de tromboembolismo pulmonar. Neumonía multifocal con patrón altamente sugerente de Covid 19. Signos de enfermedad pulmonar difusa con elementos de fibrosis. Ateromatosis aórtica. Leve dilatación de la arteria pulmonar. Hernia hiatal.